TC de tórax

Hallazgos:
Examen técnicamente adecuado, con correcta opacificación de la arteria pulmonar y sus ramas. No se identifican defectos de llenado en el árbol arterial pulmonar. El tronco de la arteria pulmonar mide 22 mm. Grandes vasos mediastínicos de trayecto y calibre conservados. Corazón de tamaño normal. No se observa engrosamiento ni derrame pericárdico. No se visualizan adenopatías hiliares ni mediastínicas. Pulmones adecuadamente insuflados. No se observan focos de condensación ni nódulos de aspecto sospechoso. No se identifica derrame ni engrosamiento pleural. Tampoco hay evidencia de neumotórax. Esqueleto torácico sin evidencia lesiones traumáticas ni destructivas.

Impresión:
Examen sin evidencia de tromboembolismo pulmonar.